Hallazgos:
Árbol tráqueo bronquial principal permeable. Escasas secreciones en tráquea y bronquio fuente derecho. Han aparecido múltiples nuevos nódulos pulmonares en ambos campos pulmonares y de distribución al azar. La mayoría de los nódulos sólidos previamente descritos han aumentado de tamaño, con algunos de estos que muestran cavitación. A modo de ejemplo la lesión de mayor tamaño ubicada en el segmento basal posterior del lóbulo inferior izquierdo era de 16mm y actualmente mide 20mm. No se observan focos de condensación. Superficies pleurales y pericardio sin alteraciones. Grandes vasos mediastínicos de calibre y trayecto conservados. Fina calcificación parietal del arco aórtico. Corazón de tamaño normal. No se observa linfonodos mediastínicos mayores de 10 mm. Ya no se identifican las adenopatías axilares. Linfonodos hiliares de hasta 8 mm. Disminución de tamaño de la adenopatía hiliar derecha visualizada en estudio previo. Alteración de la estructura ósea de los elementos posteriores T5 y del cuerpo de T6, sin cambios. No se han agregado lesiones óseas de aspecto infiltrativo evidente.

Impresión:
Múltiples nódulos pulmonares bilaterales de aspecto metastásico, que han aumentado en número y tamaño. Disminución de tamaño las adenopatías descritas en estudio previo. Resto sin cambios.